TC de tórax
Hallazgos: Artefactos debido a elementos de fijación de columna dorsal. Tráquea y bronquios principales permeables. Pulmones bien insuflados. Finas bandas atelectásicas en la língula. No observo focos de consolidación parenquimatosa pulmonar o nódulos sospechosos. Corazón y vasos del mediastino de calibre y trayecto conservado. No observo derrame pericárdico. Calcificaciones del arco aórtico. No observo adenopatías.
Impresión: Sin evidencia de diseminación neoplásica torácica. No se demostró lesión neoplásica primaria pulmonar.